Tomografía computada de tórax

Descripción de hallazgos:
Leve artefacto de movimiento. Vía aérea principal permeable, con algunas imágenes de secreciones en el lumen de la tráquea y bronquio fuente derecho. Ascenso del hemidiafragma derecho. Opacidades mal delimitadas en vidrio esmerilado en los lóbulos superiores, de predominio peribroncovascular, con algunos focos de relleno alveolar nodulares en su espesor, mayores a izquierda. Atelectasias subsegmentarias en lóbulos inferiores. No se observa derrame pleural ni neumotórax. Grandes vasos mediastínicos de trayecto y calibre normales, con algunas placas de ateroma parcialmente calcificadas parietales aórticas. Corazón de tamaño conservado. Calcificaciones en arterias coronarias. Linfonodos mediastínicos e hiliares de tamaño normal.

Impresión:
Opacidades en vidrio esmerilado y pequeños focos de relleno alveolar en los lóbulos superiores mayores a izquierda, de aspecto inespecifico, posiblemente de naturaleza infecciosa. Ateromatosis cálcica aórtica y de arterias coronarias.